Hallazgos: Tráquea y bronquios permeables, de calibre conservado. Parénquima pulmonar de estructura normal, sin focos de condensación ni nódulos. Leve reticulado basal periférico, que podría corresponder a una enfermedad intersticial inicial. Grandes vasos de trayecto y calibre conservado. Corazón de tamaño normal. Pericardio sin alteraciones. Linfonodos hiliares y mediastínicos normales. Esófago torácico sin alteraciones evidentes en su pared, con contenido aéreo y líquido en su lumen. Hay discreta cantidad de líquido periesofágico a la altura de la carina. No hay neumomediastino. No se observan signos inflamatorios del tejido adiposo mediastínicos ni colecciones periesofágicas.
Impresión diagnóstica: Discreta cantidad de líquido periesofágico sin otras alteraciones. Signos de enfermedad pulmonar intersticial leve. Arterio-esclerosis aórtica.